TC de tórax
Hallazgos: Adecuado contraste a nivel de la arteria pulmonar y de sus ramas segmentarias. No se observan defectos de llene sugerentes de trombos. Tronco de la arteria pulmonar mide 31 mm. Cámaras cardíacas de tamaño normal. No se observa desviación septal. Relación VD/VI menor a uno. Aorta torácica de calibre normal. Linfonodos mediastínicos de tamaño normal. Árbol traqueobronquial principal permeable. No se observan imágenes de condensación. No se observa derrame pleural ni neumotórax. Reservorio de quimioterapia con catéter subclavio izquierdo con extremo distal en vena cava superior. Aumento de densidad del tejido adiposo circundante a las venas braquiocefálica, subclavia y axilar a izquierda, sugerente de edema. Pequeño nódulo subcutáneo de 6 mm en la pared torácica anterolateral derecha, inespecífico.
Impresión diagnóstica: Examen sin evidencias de tromboembolismo pulmonar.